Informe de TC de tórax
Hallazgos: Árbol traqueo-bronquial principal permeable. No se identifican focos de condensación. Dos nódulos sólidos de 3 mm en segmento anterior del lóbulo superior derecho (107) y en lóbulo medio (imagen 160). Pequeños nódulos bilaterales con patrón de calcificación benigno, los dos de mayor tamaño en el segmento anterior del lóbulo superior izquierdo de 5 mm (imagen 102 y 111). Grandes vasos mediastínicos de trayecto y calibre normal. No se observa derrame pleural ni pericárdico. No se observan linfonodos mediastínicos ni hiliares mayores de 10 mm. Corazón de tamaño normal. No se observan lesiones óseas traumáticas ni destructivas evidentes en esqueleto torácico.
Impresión: Pequeños nódulos sólidos derechos, indeterminados.